Descripción de hallazgos:
Árbol traqueo-bronquial principal permeable. Masa pulmonar sólida heterogénea de 54 x 44 mm en segmento basal posterior del lóbulo inferior derecho y nódulos pulmonares sólidos bilaterales de distribución aleatoria laterales, algunos parcialmente calcificados. No se observa focos de condensación. Atelectasia parcial del lóbulo medio, asociado a bronquiectasias cilíndricas y enfisema focal. Atelectasias lineales en lóbulo inferior izquierdo. Enfisema centrolobulillar aislado en el lóbulo inferior derecho. No se observa derrame pericárdico. Derrame pleural laminar derecho. Corazón de tamaño normal. Calcificación de arterias coronarias. Grandes vasos mediastínicos de trayecto y calibre normales. Ateromatosis cálcica en arco aórtico y aorta descendente. No se observa linfonodos mediastínicos aumentados de tamaño. Esqueleto torácico sin lesiones traumáticas ni destructivas. Masa hipervascular heterogénea de 55 x 52 mm en la cabeza pancreática y tercera porción del duodeno, asociada a dilatación de la vía biliar extrahepática.

Impresión:
Masa pulmonar derecha y nódulos pulmonares bilaterales compatibles con implantes secundarios. Masa pancreática y de tercera porción del duodeno compatible con implante secundario. Atelectasia parcial del lóbulo medio. Ateromatosis aorto - coronaria.